TOMOGRAFÍA COMPUTADA DE TÓRAX

DESCRIPCIÓN DE HALLAZGOS:
Aorta torácica de calibre normal. Placa ateromatosa no complicada del arco aórtico, no hay evidencia de placas polipoideas o móviles en el arco. Troncos supraaórticos con secuencia de origen convencional, permeables en segmento visibles. Arteria pulmonar de calibre normal. Corazón de tamaño conservado, orejuela aurícula izquierda permeable. Tráquea y bronquios centrales permeables, pulmones insuflados, con enfisema leve. Nódulo de 3 mm en el lóbulo inferior izquierdo (imagen 200), sin variación con respecto estudio previo.

IMPRESIÓN DIAGNÓSTICA:
Ateroma no complicado del arco aórtico. Pequeño nódulo pulmonar estable.